Tomografía computada de tórax

Hallazgos:
Árbol traqueo-bronquial principal permeable. Algunas opacidades alveolares mal definidas en el LSD y en la periferia del LM, asociadas a tenue vidrio esmerilado, de distribución en parche, con bronquiolectasias aisladas y signos de disminución de volumen. Nódulo subsólido de 4 mm en el segmento lateral del lóbulo medio, no evidente en examen previo (imagen 82). Pequeño nódulo de 2 mm en segmento lateral del lóbulo medio sin cambios. Pequeño nódulo subpleural de 2 mm en el LM. Mínimo enfisema paraseptal en los lóbulos superiores. No se observa derrame pleural. Grandes vasos mediastínicos permeables y de calibre conservado. Corazón de tamaño normal. Linfonodos mediastínicos menores de 10 mm, sin variaciones a examen previo. No se observa adenopatías axilares. Signos de mastectomía derecha y cambios de aspecto post quirúrgico en la región axilar derecha. Esqueleto torácico sin lesiones destructivas.

Impresión diagnóstica:
Los hallazgos descritos en el LSD y LM pueden corresponder a cambios post actínicos. Pequeños nódulos pulmonares derechos de naturaleza indeterminada. Mínimo enfisema pulmonar.